TOMOGRAFÍA COMPUTADA DE TÓRAX
HALLAZGOS: Adecuada opacificación de la arteria pulmonar y sus ramas, sin identificar defectos de llene en el árbol arterial pulmonar compatibles con trombos. Tronco de la arteria pulmonar de 24 mm de diámetro, normal. Cámaras cardiacas de tamaño conservado, con relación VD/VI < 1. Dispositivo de cierre en septum interauricular. Aorta y vasos supra-aórticos de calibre normal, permeables. Venas cava superior e inferior permeables. Venas subclavias con adecuado paso del medio de contraste, sin trombos endoluminales. No se obtiene representación de la vena axilar ni del segmento proximal de la vena braquial derechas. Árbol traqueo-bronquial principal permeable. No se observa imágenes de condensación ni nódulos sospechosos. No se observa derrame pleural. No se observa adenopatías mediastínicas ni hiliares. Esqueleto torácico sin lesiones traumáticas ni infiltrativas evidentes. Imagen nodular hipervascular de 26 mm en el segmento VIII hepático que se homogeniza con el parénquima hepático en fase venosa.
IMPRESIÓN DIAGNÓSTICA: Signos de trombosis crónica de las venas axilar y braquial derechas. Lesión focal hipervascular hepática derecha, puede corresponder a hiperplasia nodular focal. Se sugiere estudiar dirigidamente.